Informe de TC de tórax

Antecedentes: COVID grave. Crítico crónico. Shock séptico foco desconocido. Se compara con tomografía del 19 de junio. Hallazgos Traqueostomía y cánula traqueal bien posicionada, a 44 mm de la carina. Secreciones en vía aérea, abundantes proximal a traqueostomía. La extensión del compromiso pulmonar no ha variado significativamente, sin embargo, las condensaciones ahora corresponden principalmente a retículo y vidrio esmerilado, asociado a bronquiectasias y bronquiolectasias por tracción, persistiendo condensaciones en el lóbulo inferior derecho y en la periferia del lóbulo superior derecho. Han aparecido imágenes de panalización periféricas en el pulmón derecho y algunos quistes aéreos. Disminución de volumen de los lóbulos inferiores, especialmente del derecho. Leve enfisema pulmonar paraseptal. Derrame pleural derecho de escasa cuantía. Leve neumotórax izquierdo y moderado neumomediastino. No se identificaron adenopatías, linfonodos subcarinal calcificado. Sonda enteral con extremo distal en antro gástrico. Espondilosis dorsolumbar multisegmentaria, no se observan lesiones óseas agresivas. Catéteres centrales periféricos bilaterales con extremos en vena cava superior. Grandes vasos mediastínicos permeables. Calcificaciones parietales aórticas y en troncos supraaórticos. Aumento difuso de tamaño de la glándula tiroides. Corazón de tamaño normal, no se observa derrame pericárdico.

Impresión diagnóstica:
Significativa disminución de la neumonía multifocal previamente descrita, que, sin embargo, ha evolucionado a elementos de fibrosis pulmonar. Leve neumotórax izquierdo y neumomediastino moderado. Leve derrame pleural derecho. Ateromatosis aórtica. Bocio difuso.